Informe de TC de tórax

Hallazgos:
Árbol traqueo-bronquial principal permeable. Opacidades reticulares periféricas, con relativo respeto subpleural en LSD y segmento apical del LID. No se observa panalización. Atelectasia subsegmentaria basal derecha. No se observa nódulos mayores de 4 mm. Pequeño nódulo completamente calcificado en el segmento basal lateral del lóbulo inferior derecho, benigno. No se observa imágenes de condensación. Superficies pleurales y pericardio sin alteraciones. No se observa derrame pleural. Corazón de tamaño normal. Pequeñas calcificaciones coronarias. Aorta y arteria pulmonar de calibre normal. Ateromarosis aortica, con placas hipodensas de superficie algo irregular en la aorta descendente. No se observa adenopatías mediastínicas. Linfonodos hiliares derechos de hasta 8 mm. Esqueleto torácico sin lesiones traumáticas ni infiltrativas evidentes. Dilatación de la via biliar y aerobilia. Nefrolitiasis bilateral.

Impresión diagnóstica:
Signos de enfermedad pulmonar intersticial leve, sin caracteres de especificidad. Pequeños linfonodos hiliares derechos, inespecíficos. Ateromatosis aortica y coronaria.